Informe de TC de tórax
Antecedentes clínicos: Tromboembolismo pulmonar, disnea y hemoptisis post pabellón.
Descripción de hallazgos: Vía aérea principal permeable. Bronquio traqueal para el segmento apical del lóbulo superior derecho, como variante anatómica, de base amplia, mide 10 mm de diámetro. Relleno alveolar y vidrio esmerilado difuso nodular confluente bilateral. No se observa derrame pleural ni neumotórax. Grandes vasos mediastínicos permeables y de calibre conservado. Vena cava superior izquierda drenando al seno coronario, como variante anatómica. No se observa vena innominada. No se observa defectos de llene en el árbol arterial pulmonar sugerente de trombos. Corazón de tamaño conservado, no se observa derrame pericárdico. No se identifica adenopatías mediastínicas ni lesiones óseas destructivas. En los cortes altos del abdomen no se visualiza el riñón derecho.
Impresión diagnóstica: Relleno alveolar difuso bilateral, sugerente de hemorragia alveolar. Bronquio traqueal para el lóbulo superior derecho y vena cava superior izquierda persistente, como variantes anatómicas.